Informe de TC de tórax

Hallazgos:
Árbol tráqueo-bronquial principal permeable con paredes difusamente calcificadas. Grandes vasos mediastínicos de trayecto y calibre normal. Aorta tortuosa. Ateromatosis aórtica y coronaria. Pulmones bien insuflados, sin imágenes de condensación ni nódulos. Escasas opacidades reticulares basales sin significado patológico. Opacidad calcificada de aspecto cicatricial el LSI. Hernia hiatal que protruye hacia el LII produciendo una reacción atelectásica del parénquima pulmonar adyacente. No se observa derrame pleural. No se observa linfonodos mediastínicos aumentados de tamaño. Corazón de tamaño normal.

Impresión:
Escasos imágenes intersticiales basales, no significativo. Ateromatosis aórtica y coronaria. Hernia hiatal.